ANTECEDENTES: Peritonitis operada. Derrame pleural en estudio. Dolor abdominal.
DESCRIPCIÓN DE HALLAZGOS: Tráquea y bronquios permeables. Banda atelectásicas subsegmentarias basales izquierdas. Derrame pleural derecho leve con densidad en rango líquido, sin signos de tabicación. Atelectasia en el lóbulo inferior derecho, asociado al derrame. Aorta torácica y arteria pulmonar de calibre conservado. Corazón de tamaño normal. No se observan adenopatías hiliares o mediastínicas. Estructura ósea sin lesiones.
IMPRESIÓN DIAGNÓSTICA: Leve derrame pleural derecho. Atelectasia pasiva del lóbulo inferior asociado al derrame.